TOMOGRAFÍA COMPUTADA DE TÓRAX

HALLAZGOS:
Tráquea y bronquios permeables, de calibre conservado. Parénquima pulmonar sin focos de condensación ni nódulos sospechosos. Superficies pleurales normales, sin derrame. Grandes vasos del mediastino de trayecto y calibre conservado. En particular la arteria pulmonar no presenta dilatación patológica ni engrosamientos parietales. Corazón de tamaño normal. Linfonodos hiliares y mediastínicos normales. No se observan lesiones óseas.

IMPRESIÓN:
Examen sin hallazgos significativos.